TC de tórax
Hallazgos: Examen limitado parcialmente por movimiento respiratorio e hipoinsuflación. Árbol traqueo-bronquial principal permeable. Engrosamiento bronquial difuso. Pequeña bronquiectasia en lóbulo medio. No se identifican imágenes de condensación ni nódulos pulmonares de aspecto sospechoso. Granulomas calcificados bilaterales, benignos. Trazas de enfisema pulmonar centroacinar. Aorta torácica de calibre normal. Como variante anatómica la arteria vertebral izquierda nace del arco aórtico. Dilatación del tronco la arteria pulmonar, que mide 37 mm. Pericardio fino, sin derrame. No se observa derrame pleural. Corazón de tamaño normal. Se identifican algunas adenopatías hiliares bilaterales y subcarinales de hasta 12 mm. El resto de los linfonodos mediastínicos menores de 10 mm. Esqueleto torácico sin lesiones agresivas evidentes. Cambios degenerativos en columna dorsal.
Impresión: Leve enfisema pulmonar. Dilatación del tronco la arteria pulmonar, que puede reflejar hipertensión pulmonar. Adenopatías hiliares bilaterales y subcarinales, indeterminadas.